TC de tórax

Hallazgos:
Árbol tráqueo bronquial permeable. Engrosamiento bronquial bilateral. Tenue enfisema centrolobulillar. Pequeñas opacidades nodulares en vidrio esmerilado de predominio los lóbulos superiores, algunas de ellas peribronquiales. No se identifican focos de condensación. Opacidad nodular subpleural en el lóbulo inferior derecho, de aspecto benigno. Superficies pleurales y pericardio sin alteraciones. Corazón de tamaño normal. Grandes vasos mediastínicos de calibre y trayecto habituales. Tenue ateromatosis cálcica aórtica. No se observan linfonodos mediastínicos mayores de 10 mm. Esqueleto torácico sin lesiones infiltrativas. Quistes simples renales derechos.

Impresión:
Enfisema pulmonar. Signos de bronquiolitis respiratoria.